Descripción de hallazgos: Tubo traqueal cercano a la carina, a menos de 2 cm. Pulmones hipoinsuflados. Engrosamiento difuso de paredes bronquiales en la región segmentaria y subsegmentaria, más destacado en las regiones basales especialmente en los lóbulos inferiores, donde se asocia a leve condensación subpleural, mayor a izquierda. No se observan nódulos pulmonares ni engrosamiento de septos interlobulillares. Las cisuras impresionan de grosor normal. Superficies pleurales normales. Grandes vasos de configuración y calibre conservado. Numerosas calcificaciones en pared aórtica, troncos supraaórticos y arterias coronarias. Corazón aumentado de tamaño principalmente a expensas del ventrículo izquierdo. No se observan linfonodos hiliares o mediastínicos aumentados de tamaño. Esófago normal. Sonda enteral avanzada hasta el fondo gástrico. Glándula tiroides aumentada de volumen.
Impresión: Engrosamiento difuso de paredes bronquiales y pequeños focos de condensación subpleural basal bilateral, hallazgos probablemente en el contexto de un proceso inflamatorio-infeccioso. Ateromatosis aórtica y de arterias coronarias. Corazón aumentado de tamaño. Tubo traqueal cercano a la carina. Bocio.